TC de tórax

Hallazgos:
Examen técnicamente adecuado, con buena opacificación de la arteria pulmonar y sus ramas principales. Dilatación y defecto de llene en rama para el segmento basal lateral del lóbulo inferior izquierdo, con extensión a ramas subsegmentarias, compatible con trombo. Dudoso defecto de llene lineal en la rama lobar inferior derecha. Tronco de la arteria pulmonar de 27 mm de diámetro. Cámaras cardiacas de tamaño conservado, con relación VD/VI < 1. Pericardio sin alteraciones. Restantes vasos mediastínicos de calibre y trayecto conservado. Ateromatosis cálcica aortica, coronaria y de vasos supraaórticos. No se observa linfonodos mediastínicos aumentados de tamaño. No se observa derrame pleural. Árbol traqueo-bronquial principal permeable. Atelectasias subsegmetarias bibasales, mayor a izquierda. No se identifica imágenes de condensación ni nódulos sospechosos. Acuñamientos múltiples de cuerpos vertebrales dorsales medios e inferiores y lumbares superiores. Catéter venoso subclavio izquierdo con extremo distal en insinuado en aurícula derecha.

Impresión:
Tromboembolismo pulmonar segmentario izquierdo sin signos de sobrecarga ventricular derecha. Ateromatosis aortica, coronaria y de vasos supraaórticos.